DESCRIPCIÓN DE HALLAZGOS: Tráquea y bronquios principales permeables, de calibre normal. Pulmones adecuadamente insuflados. Opacidades en vidrio esmerilado y reticulares finas periféricas bilaterales de predominio en lóbulos inferiores, sin panal. Enfisema paraseptal y centrolobulillar moderado. No se observa condensación, nódulos, derrame pleural ni neumotórax. Lesión nodular paraesofágica baja derecha de 17 mm (imagen 222) que plantea diagnóstico diferencial entre adenopatía versus lesión quística. Adenopatía hiliar derecha de 10 mm, inespecífica. No observo otras imágenes de adenopatías hiliares o mediastínicas. Corazón de tamaño normal. Sin derrame pericárdico. Grandes vasos mediastínicos de trayecto y calibre normal. Ateromatosis mixta aorto coronaria. Esqueleto torácico sin lesiones infiltrativas ni traumáticas evidentes. Espondilosis dorsal.
IMPRESIÓN DIAGNÓSTICA: Lesión paraesofagica de naturaleza incierta, se podría caracterizar con RM de mediastino. Enfisema pulmonar moderado y signos de bronquiolitis respiratoria con fibrosis, en el espectro de enfermedad pulmonar por tabaco. Ateromatosis aortocoronaria.